Informe de TC de tórax
Antecedentes clínicos de derrame pleural izquierdo con resultado exudativo Mononuclear. TBC versus mesotelioma. Se dispone de tomografía computada previa del 20 de febrero del 2018 para comparar. Hallazgos. El hemitórax izquierdo ha disminuido globalmente de volumen y el mediastino se ha desplazado a este mismo lado. Ha disminuido significativamente el derrame pleural izquierdo, actualmente leve y con engrosamiento de contorno liso y bien definido sin imágenes nodulares en su espesor. En el lóbulo inferior izquierdo se observa una atelectasia de morfología redonda que compromete los segmentos basales. Persiste la atelectasia en el segmento lingular que ha aumentado al comparar con el estudio anterior. Se ha agregado leve derrame pleural derecho. En el resto del parénquima se identifica algunos septos engrosados y cambios fibrosos en la base del hemitórax derecho que estaban presentes previamente. No se observan nódulos sospechosos. Corazón con dilatación de cavidades de hasta 50 mm el ventriculo izquierdo y dilatación auricular ipsilateral. Arteria pulmonar de calibre conservado. Aorta de calibre normal, elongada, con placas de ateroma las paredes. Elongación de tronco vasculares supraaórticos y pequeñas placas de ateroma calcificada en las paredes. Ganglios hiliares izquierdos aumentados levemente de tamaño. Hernia de hiato por deslizamiento. Fractura del arco anterior de la sexta costilla izquierda.
Impresión diagnóstica: Disminución de volumen global de pulmón izquierdo Disminución del derrame pleural izquierdo y engrosamiento pleural de aspecto crónico. Atelectasia redonda en el lóbulo inferior izquierdo. Aumento de la atelectasia redonda de la língula. Leve derrame pleural derecho.